TOMOGRAFÍA COMPUTADA DE TÓRAX
HALLAZGOS: Árbol traqueo bronquial principal permeable. Impactación mucosa del bronquio para el segmento lateral de LM. Traqueostomía se encuentra a 45 mm de la carina. No se observan imágenes de condensación. Bandas atelectásicas bibasales subsegmentarias. Pequeño nódulo de 4 mm en segmento lateral del lóbulo inferior izquierdo, posiblemente por impactación mucosa. Derrame pleural derecho, asociado a atelectasias pasivas. Corazón de tamaño normal. Pericardio sin alteraciones. Grandes vasos mediastínicos de calibre y trayecto conservados. No se observa linfonodos mediastínicos aumentados de tamaño. Esqueleto torácico sin lesiones óseas destructivas. Catéter venoso yugular derecho y subclavio izquierdo, con extremos distales insinuados en aurícula derecha. Sonda enteral avanzada al estómago. En relación el tercio distal del esófago se observa varices.
IMPRESIÓN DIAGNÓSTICA: Derrame pleural derecho, leve atelectasia bibasales. Varices esofágicas.